INFORME DE TC DE TÓRAX

HALLAZGOS:
Árbol traqueo bronquial principal permeable. Grandes vasos mediastínicos de calibre y trayecto normales. Opacidad nodular de 6 mm en el segmento lingular inferior (imagen 166), y dos pequeños nódulos de 3 mm en el LSI (imágenes 110 y 141, respectivamente) sin cambios entre los controles. Enfisema centrolobulillar y paraseptal ambos lóbulos superiores, sin cambios Opacidades lineales irregulares y retículo intralobulillar en la periferia de ambos lóbulos inferiores, de similares características. Patrón reticular fino, periférico con predominio de lóbulos inferiores, sin cambios significativos respecto a estudio previo. No se observa derrame pleural ni pericárdico. No se observan adenopatías mediastínicas Corazón de tamaño normal. Ateromatosis calcificada de arterias coronarias. Reservorio de quimioterapia en la región pectoral derecha, con catéter venoso yugular derecho que tiene su extremo distal en vena cava superior. Esqueleto torácico sin lesiones óseas destructivas. Dilatación del esófago torácico similar a examen anterior.

IMPRESIÓN DIAGNÓSTICA:
Examen sin cambios en relación a exámenes previos.